Tomografía computada de tórax
Hallazgos: Tráquea y bronquios fuentes permeables. Se mantiene engrosamiento de las paredes bronquiales de forma bilateral, con impactación mucosa y bronquiectasias cilíndricas y varicosas en la base derecha. Disminución de calibre del bronquio intermedio, a 3 mm. Enfisema panlobulillar en los lóbulos inferiores. Patrón en mosaico pulmonar bilateral con disminución de calibre de las estructuras vasculares. Han disminuido los nodulillos centrolobulillares y focos de relleno alveolar del lóbulo superior derecho, pero persiste el relleno alveolar del lóbulo inferior derecho. Ha aparecido vidrio esmerilado en el segmento apicoposterior del LSI. Opacidades pleuropulmonares apicales derechas. En segmento basal anteromedial en relación a la cisura, ha aparecido un nódulo bien definido sólido, de 7 mm (133). Diminución del derrame pleural, de cuantía leve a izquierda. No se observa derrame a derecha. Corazón de tamaño normal. Aumento del derrame pericárdico, actualmente moderado. Aorta de trayecto tortuoso, de calibre normal. Ateromatosis calcificada en aorta, vasos supraaórticos y vasos coronarios. Tronco de la arteria pulmonar mide 29 mm. No se observa linfonodos mediastínicos mayores de 10 mm. Esqueleto torácico sin lesiones óseas destructivas. Secuelas de fracturas costales derechas. Sonda enteral en esófago del extremo distal en estómago.
Impresión: Bronquiectasias del LID y signos de bronquiolitis constrictiva bilateral. Diminución del compromiso inflamatorio del LSD. Persistencia del relleno alveolar del LID y aparición de vidrio esmerilado en el LSI. Nódulo pulmonar del lóbulo inferior izquierdo, indeterminado. Moderado derrame pericárdico, de mayor cuantía. Leve derrame pleural izquierdo. Enfisema panlobulillar bibasal. Ateromatosis aortocoronaria.